TOMOGRAFÍA COMPUTADA DE TÓRAX
DESCRIPCIÓN DE HALLAZGOS: Se obtiene contraste adecuado de la arteria pulmonar. Examen técnicamente limitado por abundantes artefactos de movimiento (incapacidad de la paciente para mantenerse en apnea inspiratoria). El tronco de la arteria pulmonar se observa dilatado, mide 3,4 cm. No se observa defectos de llene sugerentes de trombo hasta ramas segmentarias. Signos de edema en el intersticio axial peribroncovascular. También se observan algunos septos engrosados compatibles con edema. En ambos pulmones se observa áreas de atenuación en vidrio esmerilado, posiblemente sólo por hipopinsuflación pulmonar. Derrame pleural laminar bilateral. Placas ateromatosas calcificadas en aorta y arterias coronarias. Ganglios calcificados en la ventana aortopulmonar y en mediastino medio. Cámaras cardiacas de tamaño normal. Aumento de tamaño de la glándula tiroidea. Nódulo hipodenso de 18 mm de diámetro en el lobulo tiroideo izquierdo.